HALLAZGOS: Árbol traqueo bronquial principal permeable. No se observa focos de condensación ni derrame pleural. Pequeño nódulo de 6 mm de disposición subpleural, en el segmento basal posterior del lóbulo inferior derecho (imagen 184). Pequeño nódulo de 3 mm en segmento basal posterior del lóbulo inferior izquierdo, que impresiona corresponder a impactación mucosa. Corazón de tamaño conservado. Pericardio sin alteraciones. Grandes vasos mediastínicos de trayecto y calibre conservado. No se observa linfonodos mediastínicos mayores de 10 mm. Linfonodo paracardiaco derecho de 4 mm. No se identifica lesiones óseas traumáticas ni destructivas en esqueleto torácico.
IMPRESIÓN DIAGNÓSTICA: Pequeño nódulo pulmonar basal derecho, de naturaleza indeterminada.